Tomografía computada de tórax

Hallazgos:
Árbol traqueo-bronquial principal permeable. Pulmones adecuadamente insuflados, sin imágenes de condensación. Atelectasias subsegmentarias bibasales. Enfisema pulmonar paraseptal y centrolobulillar leve. Nódulo de 2 mm en el segmento anterior del LSD (im 74). Nódulo de 3 mm en el segmento ápico posterior del LSI (im 54). Tenues opacidades en vidrio esmerilado bibasales. Opacidad pulmonar periférica en el segmento lateral del lóbulo medio, asociada a ascenso diafragmático, leve dilatación bronquial y retracción del parénquima adyacente. Superficies pleurales y pericardio sin alteraciones. Corazón de tamaño normal. Calcificaciones coronarias. Grandes vasos mediastínicos de trayecto y calibre normales. Ateromatosis aórtica cálcica. No se observa linfonodos mediastínicos aumentados de tamaño. En el hilio izquierdo se observa algunos linfonodos calcificados. Esqueleto torácico sin lesiones traumáticas ni infiltrativas evidentes. Lesión de aspecto quística renal izquierda de 24 mm.

Impresión diagnóstica:
Enfisema pulmonar leve. Opacidad pulmonar de aspecto residual en el lóbulo medio. Pequeños nódulos pulmonares de naturaleza indeterminada. Tenue vidrio esmerilado bibasal, que puede ser hipoventilatorio o traducir fenómenos de descamación en relación con hábito tabáquico. Ateromatosis cálcica aórtica y coronaria.